TC de tórax
Descripción de hallazgos: Árbol traqueo-bronquial principal permeable. Corazón de tamaño normal. No se observa derrame pericárdico. Grandes vasos mediastínicos de trayecto y calibre normales. Pulmones de volumen normal, con focos de relleno alveolar y opacidades en vidrio esmerilado Enfisema paraseptal. No se observan linfonodos mediastínicos aumentados de tamaño. Adenopatia hiliar izquierda de 13 mm. No se observa derrame pleural. Esqueleto torácico sin lesiones traumáticas ni infiltrativas evidentes.
Impresión: Compromiso alveolar multifocal posiblemente de naturaleza inflamatoria-infecciosa, es menos probable que corresponda a edema o hemorragia alveolar difusa. Correlacionar con antecedentes clínicos. Enfisema paraseptal. Adenopatia hiliar izquierda.